Informe de TC de tórax
Antecedentes clínicos de Ca de colon en control. Tabaquismo detenido. Hallazgos. Tráquea y bronquios de calibre normal, permeable. Dilatación bronquial cilíndrica y impactación mucosa en el lóbulo medio. Enfisema centrolobulillar con remodelación del lobulillo en ambos lóbulos superiores asociado a bullas. Leve vidrio esmerilado pulmonar bilateral periférico mayor en ambos lóbulos inferiores asociado a leve engrosamiento intersticial. Se observan además algunos quistes pulmonares. Algunos nódulos no mayor de 2mm bilateral. Granuloma en LSD. No se identifican áreas de condensación. No hay evidencias de derrame pleural. Corazón de tamaño normal. Placas de ateroma calcificadas en arterias coronarias. Arteria pulmonar de calibre conservado. Aorta de calibre normal, con placas de ateroma calcificada las paredes. Vena cava superior y troncos vasculares supraaórticos de calibre normales. Origen de AC común izquierda desde tronco braquiocefálico. No se identifican adenopatías mediastínicas. Signos daño hepático crónico. Esófago sin lesiones. Varices periesofágicas. No se identifican lesiones óseas destructivas. Leves cambios degenerativos de la columna dorsal.
Impresión diagnóstica: Enfisema pulmonar confluente en ambos lóbulos superiores asociado a algunos cambios fibrosos basales. Pequeñas varices periesofágicas. Ateromatosis aortocoronaria.